Informe de TC de tórax
Descripción de hallazgos: Tráquea y árbol principal bronquial permeables. Se han resuelto los focos de condensación y el engrosamiento septal bilaterales, manteniéndose alguna áreas en vidrio esmerilado peribroncovascular en los lóbulos superiores y, en menor medida, en los segmentos superiores de los lóbulos inferiores. Ha disminuido el derrame pleural, actualmente de leve cuantía a izquierda. Se mantiene el enfisema paraseptal sustancial. Corazón de tamaño normal, sin derrame pericárdico. Grandes vasos mediatínicos de calibre normal, el tronco de la arteria pulmonar mide 27 mm. Linfonodos paratraqueales derechos de hasta 10 mm. Sin lesiones óseas de aspecto agresivo. Pequeña lesión focal hepática hipodensa en el segmento IVb, posiblemente quiste.